Tomografía computada de tórax

Hallazgos:
Árbol traqueo-bronquial principal permeable. Pulmones adecuadamente insuflados, con opacidad en vidrio esmerilado de predominio en segmento apicoposterior del LSI, en menor medida en la língula, donde se aprecian algunas bandas atelectásicas. Se identifican otros focos en vidrio esmerilado a nivel bibasal, donde también existen alunas bandas atelectásicas. Grandes vasos mediastínicos de trayecto y calibre normales, con extensa placa hipodensa de bordes irregulares en el aspecto antero lateral derecho de la aorta torácica descendente, que se extiende hasta el nivel de la emergencia del tronco celiaco. Adenopatías subaorticas de hasta 12mm Superficies pleurales y pericardio sin alteraciones. No se identifica derrame pleural ni pericárdico. Corazón de tamaño normal. Esqueleto torácico sin lesiones traumáticas ni infiltrativas evidentes.

Impresión:
Focos de vidrio esmerilado de predominio en segmento apicoposterior del LSI, en menor medida en la língula, asociado a algunas adenopatías mediastínicas, lo que puede estar en el contexto de un cuadro inflamatorio infeccioso. Extensa placa de ateroma de aspecto vulnerable de la aorta torácica.